TC de tórax
Descripción de hallazgos: Tráquea y bronquios principales permeables, de calibre normal. Secreciones en tráquea. Cambios post quirúrgicos de lobectomía media, con leve disminución del bolsillo de líquido adyacente al plano de sutura. Bandas parenquimatosas cicatriciales en segmento anterior de lóbulo inferior derecho. Nódulo sólido de 6 mm en el segmento basal posterior del LID, (imagen 152), sin cambios. Pequeña opacidad nodular en vidrio esmerilado en segmento ápico posterior del LSI (imagen 88), estable. Derrame pleural derecho leve a moderado, sin signos de loculación y de similar cuantía. Corazón de tamaño normal. Calcificaciones coronarias. Leve cantidad de líquido pericárdico, sin cambios. Grandes vasos mediastínicos permeables y de calibre normal. No se observan adenopatías mediastínicas ni axilares. Reservorio de quimioterapia en región pectoral derecha, con el extremo distal del catéter en la vena cava superior. Esqueleto torácico sin lesiones agresivas. Aumento difuso de la densidad ósea, que puede estar en contexto de cambios osteodistróficos por enfermedad renal.
Impresión: Nódulo pulmonar sólido derecho, estable. Nódulo pulmonar en vidrio esmerilado del LSI, sin cambios. Persiste el derrame pleural derecho sin variación significativa. Resto del estudio sin cambios.